TOMOGRAFÍA COMPUTADA DE TÓRAX

HALLAZGOS:
Se obtiene contraste adecuado de la arteria pulmonar y sus ramas. El tronco de la arteria pulmonar se observa de calibre normal. No se observa defecto de llene sugerente de trombo hasta ramas segmentarias. Cámaras cardíacas de tamaño normal. Aorta de calibre normal, con algunas placas calcificadas en sus paredes. No se observa linfonodos mediastínicos aumentados de tamaño. No se observa derrame pleural. Enfisema pulmonar. Pequeño focos de condensación periféricos en los lóbulos inferiores posiblemente por fenómenos atelectásicos. Nódulos pulmonares calcificados bilaterales de aspecto residual. Fracturas costales antiguas a izquierda.